Descripción de hallazgos:
Aorta torácica permeable en todos sus segmentos, con aumento de diámetro fusiforme en la raíz aórtica y aorta ascendente, hasta la región previa al nacimiento de del tronco braquiocefálico derecho. Válvula aórtica tricúspide. Se detallan las medidas de la aorta a continuación: Segmento Medida (mm) Anillo valvular aórtico 30 Porción sinusal 50 Unión sino-tubular 44 Aorta ascendente proximal 42 Aorta ascendente distal 38 Arco aórtico transverso 31 Arco aórtico distal 31 Istmo 31 Aorta descendente 28 Aorta infradiafragmática 23 Aorta a la altura del tronco celíaco 23 Aorta a la altura de la arteria mesentérica superior 20 Aorta a la altura de las arterias renales 21 Aorta infrarrenal 20 El resto de los vasos mediastínicos de trayecto y calibre normales. El tronco de la arteria pulmonar mide 31 mm. Corazón de tamaño normal. Discreto engrosamiento concéntrico del miocardio. Ateromatosis coronaria en el territorio de la DP. No se observan linfonodos mediastínicos aumentados de tamaño. Superficies pleurales y pericardio sin alteraciones. Árbol traqueo-bronquial principal permeable. Pulmones adecuadamente insuflados, sin imágenes de condensación ni nódulos sospechosos. Algunos pequeños nódulos calcificados en el segmento medial del LM. Nódulo tiroideo derecho hipodenso de 7 mm. Esqueleto torácico sin lesiones.

Impresión diagnóstica:
Dilatación aneurismática de la aorta ascendente con compromiso de la raíz aórtica. Ateromatosis coronaria.